Hallazgos:
Examen técnicamente adecuado, con buena opacificación de la arteria pulmonar y sus ramas. No se observan defectos de llene endovasculares en el árbol arterial pulmonar compatibles con trombos. Tronco de la arteria pulmonar de 25 mm de diámetro. Relación VD/VI < 1. Ambos valores en rango normal. Grandes vasos mediastínicos sin alteraciones. Persiste masa pulmonar de 31 mm en el segmento superior del lóbulo inferior derecho, en íntima relación con el bronquio segmentario, sin cambios significativos respecto a examen previo. Atelectasia segmentaria basal posterior y basal medial derecha, no visibles en examen previo. Leve derrame pleural derecho, no visible en examen previo. Adenopatía de centro hipodenso, de 18 mm de diámetro en el hilio pulmonar derecho, sin cambios significativos respecto a examen previo. Corazón de tamaño normal. Pericardio sin alteraciones. Se observan numerosas lesiones óseas de predominio lítico, visualizadas en examen previo, las de mayor tamaño comprometiendo los arcos costales posteriores a derecha, con extenso componente de partes blandas. Persisten también las lesiones óseas en los cuerpos vertebrales dorsales y esternón.

Impresión:
Examen sin evidencias de tromboembolismo pulmonar. Neoplasia broncogénica primaria del lóbulo inferior derecho con diseminación nodal y múltiples implantes óseos, sin cambios significativos respecto a examen previo. Atelectasias segmentarias basales derecha, no visibles en examen previo. Leve derrame pleural derecho, no visible en examen previo.